TC de tórax

Descripción de hallazgos:
Árbol traqueo-bronquial principal permeable. Pulmones adecuadamente insuflados, sin imágenes de condensación ni nódulos. Derrame pleural izquierdo de leve cuantía , laminar derecho. Corazón de tamaño normal. Grandes vasos mediastínicos de trayecto y calibre normales. No se observan linfonodos mediastínicos aumentados de tamaño. Fracturas de rasgo oblicuo discretamente cabalgadas en los arcos costales posteriores de la cuarta, sexta y séptima costillas.

Impresión diagnóstica:
Fracturas de rasgo oblicuo discretamente cabalgadas en los arcos costales posteriores de la cuarta, sexta y séptima costillas. Derrame pleural bilateral, laminar a derecha y leve a izquierda